Tomografía computada de tórax

Hallazgos:
Vía aérea principal permeable. No se observa imágenes de condensación. Nódulos subpleurales en los segmentos superior y basal posterior del LID de 8 mm y 6 mm respectivamente (imagen 208 y 259)) y en segmento anterior de lóbulo superior izquierdo de 3 mm (imagen 181). sin cambios. Las nódulos sólidos de los segmentos anterior del lóbulo superior derecho de 5 mm ( imagen 160) y dos nódulos de 4mm del LSI (imágenes 133 y 156), tampoco muestran cambios significativos en tamaño. Opacidad nodular subsólida de 4mm en segmento superior del lóbulo inferior derecho (imagen 215), sin cambios. Pequeños nódulos calcificados derechos, sin variaciones No han aparecido nuevos nódulos mayores de 3mm. Pericardio sin alteraciones No se observa derrame pleural. Corazón de tamaño normal. Calcificaciones coronarias. Grandes vasos mediastínicos permeables. Calcificaciones aórticas y en troncos supraaórticos. Reservorio de quimioterapia con extremo de catéter en vena cava superior. No se observa adenopatías mediastínicas. Pequeño nódulo tiroideo derecho de 7 mm Esqueleto torácico sin lesiones de aspecto agresivo.

Impresión:
Estabilidad tamaño de las nódulos pulmonares que se controlan. Ateromatosis aortocoronaria.